Informe de TC de tórax

Hallazgos:
Se logra adecuado contraste a nivel de arteria pulmonar y ramas segmentarias. No se observan defectos de llene sugerentes de trombos. Arteria pulmonar a nivel de la bifurcación de calibre normal, mide 29mm. Cámaras cardiacas de tamaño normal, sin desviación de septo y con relación VD/VI menor a 1. No se observa derrame pericárdico. Árbol tráqueo-bronquial principal permeable. Tubo endotraqueal con su extremo distal a 1cm de la carina. Grandes vasos mediastínicos de trayecto y calibre normal. Focos de condensación de distribución asimétrica, distribuidos preferentemente en lóbulos inferiores, con algunas áreas en vidrio esmerilado y árbol en brote de predominio periférico. Leve derrame pleural bilateral, mayor a izquierda. No se observa linfonodos mediastínicos aumentados de tamaño.

Impresión diagnóstica:
Examen sin evidencias de tromboembolismo pulmonar. Focos de condensación bilaterales compatibles con neumonía multifocal. Derrame pleural bilateral de escasa cuantía.